DESCRIPCIÓN DE HALLAZGOS: Aorta torácica se aprecia elongada, con segmento ascendente y arco de calibre conservado A nivel de la aorta ascendente se observa una imagen en medialuna hiperdensa, sugerente de un hematoma intramural. Flap de disección desde arco aórtico, que se extiende desde el nivel del cuerpo vertebral T3 hasta arterias iliacas comunes, extendiéndose a arterias iliacas internas y externas. Tronco celiaco, arteria mesentérica superior e inferior y arterias renales se origina del lumen verdadero. Cambios de aspecto cicatricial en ápice pulmonar derecho, con disminución del volumen pulmonar a este nivel y placas pleurales. Leve derrame pleural, mayor a izquierda. Hígado de forma, tamaño y densidad normal. Quiste de aspecto simple de 7 mm en el segmento V. Vía biliar intra y extrahepática de calibre normal. Vesícula biliar moderadamente distendida, con contenido homogéneo. Páncreas, bazo, glándulas suprarrenales de forma y tamaño normal. Riñones bien posicionados, con adecuado grosor del parénquima, concentran el contraste en forma simétrica y homogénea. No hay signos de nefrolitiasis ni hidronefrosis. Vejiga moderadamente distendida, de pared fina y contenido homogéneo. Próstata de tamaño normal. Estómago moderadamente distendido, sin engrosamientos parietales evidentes. Asas de intestino delgado y marco cólico de disposición y calibre normal, sin engrosamientos parietales evidentes. No se observa liquido libre intraabdominal.
IMPRESIÓN: Signos de hematoma intramural de la aorta ascendente tipo A, asociado a disección aórtica tipo B de la clasificación de Stanford. Quiste de aspecto simple hepático. Leve derrame pleural, mayor a izquierda.